Informe de TC de tórax

Hallazgos:
Examen parcialmente limitado por artefacto de movimiento. Árbol tráqueo-bronquial principal permeable. Pulmones hipo insuflados, sin imágenes de condensación. Tenues opacidades parcheadas en vidrio esmerilado en segmentos basales del lóbulo derecho. Atelectasia completa del lóbulo medio y subsegmentaria basal posterior del lóbulo inferior izquierdo. Nódulo calcificado de 5 mm en el segmento apical del lóbulo superior derecho. No se observa derrame pleural. No se observa linfonodos mediastínicos aumentados de tamaño. Corazón de tamaño normal. Derrame pericárdico de leve cuantía. Calcificaciones en arterias coronarias. Grandes vasos mediastínicos de trayecto y calibre normal. Placas de ateroma con algunas calcificaciones en aorta y vasos arteriales supraaórticos. Hernia hiatal por deslizamiento. Prótesis mamaria izquierda.

Impresión:
Densidades en vidrio esmerilado parcheadas del lóbulo inferior derecho. En el contexto clínico adecudo podrían corresponder a foco inflamatorio-infeccioso. Atelectasias del lóbulo medio y lóbulo inferior izquierdo. Ateromatosis cálcica aórtica y coronaria. Hernia hiatal por deslizamiento.